INFORME DE TC DE TÓRAX

ANTECEDENTES CLÍNICOS:
Tumor sacro estudio.

DESCRIPCIÓN DE HALLAZGOS:
Vía aérea principal permeable. Nódulos pulmonares bilaterales sólidos de distribución aleatoria, de predominio periférico, de distintos tamaños, el mayor en el segmento medial del lóbulo medio, mide aproximadamente 19 mm. No se observa focos de condensación. No se observa derrame pleural. Grandes vasos mediastínicos permeables. Corazón de tamaño conservado, con tenues imágenes hipodensas subendocárdicas en la pared lateral del VI, que puedieran ser secuelares isquémicas. Escasas placas de ateroma parietales aórticas. No se observa adenopatías. Tiroides aumentada de tamaño, con pequeños nódulos hipodensos bilaterales. No se observa lesiones óseas destructivas.

IMPRESIÓN DIAGNÓSTICA:
Nódulos pulmonares bilaterales compatibles con implantes secundarios. Bocio nodular. Ateromatosis aórtica.